HALLAZGOS:
Tráquea y bronquios principales permeables. Estructuras vasculares mediastínicas de trayecto y calibre normales. No se observa linfonodos mediastínicos aumentados de tamaño. Bandas atelectásicas subsegmentarias en el segmento medial del lóbulo medio y segmento lingular inferior. No se observan nódulos pulmonares sospechosos. Pequeños focos de condensación peribronquiolar en el segmento basal posterior del lóbulo inferior izquierdo, segmento basal lateral y basal medial del lóbulo inferior derecho (no presentes en tomografía computada de 29/05/2019). Hernia diafragmática posterolateral derecha sin signos de complicación. Corazón de tamaño normal. Pericardio fino.

IMPRESIÓN:
Pequeños focos de condensación de aspecto inflamatorio/ infeccioso en ambos lóbulos inferiores.